Tomografía computada de tórax

Hallazgos:
Árbol tráqueo-bronquial principal permeable. Campos pulmonares sin imágenes de condensación ni nódulos sospechosos. Tenues opacidades centrolobulillares en lóbulos superiores. Grandes vasos mediastínicos de trayecto y calibre normal. Placas de ateroma, algunas calcificadas en aorta ascendente y arterias coronarias. Calcificacion de los velos aorticos. No se observa linfonodos mediastínicos aumentados de tamaño. No se aprecia derrame pleural. Corazón de tamaño normal. No se identifica derrame pericardico. Espondilosis dorsal. No se identifican lesiones destructivas en el esqueleto torácico

Impresión:
Ateromatosis aórtica y coronaria. Esclerosis de válvula aortica que se sugiere caracterizar con ecocardiografia. Bronquiolitis respiratoria.